Informe de TC de tórax
Descripción de hallazgos: Árbol tráqueo-bronquial principal permeable. Grandes vasos mediastínicos de trayecto y calibre normales. Pulmones bien insuflados, sin sombras de condensación. Nódulos de bordes netos y en vidrio esmerilado, ambos de 7 mm de diámetro: uno en segmento apicoposterior del LSI, y otro en segmento basal anterior de LID. No se observa derrame pleural. No se observa linfonodos mediastínicos aumentados de tamaño. Corazón de tamaño normal.
Impresión diagnóstica: Nódulos pulmonares en vidrio esmerilado de naturaleza indeterminada.